HALLAZGOS:
Árbol traqueo bronquial principal permeable, con leve engrosamiento de las paredes bronquiales, especialmente en lóbulos superiores. Pulmones sin focos de condensación. Enfisema de predominio paraseptal bilateral, con bulas apicales, sin cambios significativos. No se observa nódulos pulmonares mayores de 4 mm. Corazón de tamaño normal. Pericardio sin alteraciones. Grandes vasos mediastínicos de trayecto normal. Dilatación de aorta ascendente, mide 40 mm. Ateromatosis aórtica, con extensión a troncos supraaórticos. Linfonodos mediastínicos de tamaño conservado. No se observa derrame pleural. Persisten las lesiones escleróticas en columna dorsal, costillas y cintura de escapular, sin cambios significativos respecto a estudio previo. Aplastamiento de cuerpo vertebral T2, sin cambios significativos. Reservorio de quimioterapia pectoral izquierdo, con catéter cuyo extremo distal se encuentra en vena cava superior.

IMPRESIÓN:
Examen sin variaciones significativas.